Informe de TC de tórax

Descripción de hallazgos:
Árbol traqueo-bronquial principal permeable. Engrosamiento de las paredes bronquiales hiliares bilaterales, más marcado en el bronquio lobar y ramas subsegmentarias medial y lateral del lóbulo medio, con estrechamiento del lumen. Otra pequeña lesión nodular peribroncovascular de 9 mm en el segmento apicoposterior del lóbulo superior izquierdo (imagen 88) y otra imagen más pequeña de 6 mm en el mismo segmento (imagen 71). No se observa imágenes de condensación. Superficies pleurales y pericardio sin alteraciones. Corazón de tamaño normal. Grandes vasos mediastínicos de trayecto y calibre normales. No se observan linfonodos mediastínicos aumentados de tamaño. Esqueleto torácico sin lesiones destructivas.

Impresión:
Algunos signos de enfermedad de la vía aérea proximal bilateral. Engrosamiento bronquial con disminución del calibre de estructuras bronquiales del lóbulo medio, asociado a posibles lesiones nodulares peribroncovasculares del lóbulo superior izquierdo. De estimarse clínicamente necesario complementar estudio con fase contrastada.